TOMOGRAFÍA COMPUTADA DE TÓRAX
HALLAZGOS: Arteria pulmonar permeable, de calibre normal. Se observa un defecto de llene parcial en la arteria interlobar derecha que se extiende hacia el segmento lateral del lóbulo medio y superior del lóbulo inferior. Aorta permeable de calibre normal. Corazón aumentado de tamaño. Relacion VD/VI menor a 1 No se observa derrame pericárdico. Puentes coronarios. No se observan adenopatías mediastínicas. Tráquea y bronquios principales permeables. Tubo endotraqueal bien posicionado. Foco de condensación del lóbulo inferior derecho con broncograma aéreo, que realza con el medio de contraste. Banda atelectásica del lóbulo inferior izquierdo. Leve derrame pleural bilateral. Leve neumotórax derecho. Sonda enteral avanzada a abdomen.
IMPRESIÓN DIAGNÓSTICA: Signos de tromboembolismo pulmonar sin signos de sobrecarga del VD Condensación del LID que puede corresponder a neumonia o atelectasia. No impresiona corresponder a infarto (por la presencia de broncograma aéreo y el realce con el medio de contraste). Leve derrame pleural bilateral. Leve neumotórax derecho.